Informe de TC de tórax

Descripción de hallazgos:
Vía aérea principal permeable. Engrosamiento bronquial. Traqueocele derecho, sin cambios. Menor extensión de las áreas de vidrio esmerilado parcheadas de de los lóbulos superiores y regiones medias de los campos pulmonares, persistiendo este compromiso en los lóbulos inferiores. No ha aparecido panal ni bronquiectasias por tracción. Significativa resolución de los signos de bronquiolitis respiratoria. Pequeños nódulos centrolobulillares agrupados, algunos con morfología árbol en brote en el segmento medial del lóbulo medio. Leve enfisema paraseptal, sin cambios. No se identifica imágenes de condensación ni aparición de nódulos sospechosos. No se observa derrame pleural ni pericárdico. Corazón de tamaño normal. Mínima ateromatosis coronaria. Grandes vasos mediastínicos de trayecto y calibre conservados. El tronco de la arteria pulmonar mide 27 mm. No se identifica linfonodos mediastínicos aumentados de tamaño. Esqueleto torácico sin lesiones traumáticas ni destructivas.

Impresión:
Resolución de los signos de bronquiolitis respiratoria y disminución del compromiso en vidrio esmerilado bilateral, con persistencia de focos en las bases, lo que puede ser la evolución de una enfermedad intersticial relacionada a tabaco (neumonía descamativa) o ser manifestación de otra enfermedad pulmonar difusa, por lo que se sugiere controlar. Pequeño foco de bronquiolitis en el lóbulo medio. Resto del estudio sin cambios significativos.